TC de tórax

Hallazgos:
Vía aérea principal permeable, con algunas secreciones traqueobronquiales. Leve dilatación bronquial. Enfisema centroacinar moderado y paraseptal leve. Mínimo engrosamiento septal liso bilateral. Retículo, engrosamiento septal y bronquiectasias bilaterales, predominantemente en los tercios medio e inferior, de distribución preferentemente peribroncovascular y, en menor medida, en el aspecto posterior del segmento superior del LID y en la base ipsilateral, sin cambios significativos. Nódulo sólido de 5 mm en el segmento posterior del LSD (imagen 132). Focos de condensación pequeños peribroncovasculares y periféricos en los lóbulos superiores y lóbulo inferior izquierdo. Aumento del derrame pleural bilateral, actualmente de moderada cuantía, mayor a izquierda, con iniciales signos de loculación en el LSD. Corazón aumentado de tamaño, a expensas de la aurícula izquierda. Extensas calcificaciones de arterias coronarias y en planos valvulares mitral y aórtico. No se observa derrame pericárdico. El tronco de la arteria pulmonar mide 33 mm. Ateromatosis aórtica y de vasos supraaórticos. Diminución de calibre filiforme de las venas yugulares internas, con ausencia de representación en su aspecto distal, asociado a circulación colateral de la pared torácica y el mediastino, que desembocan a través de venas intercostales en la vena ácigos y a través de ésta en la vena cava superior. Venas subclavias permeables. Estenosis de las venas braquiocefálicas, la izquierda hasta 4 mm y la derecha de 6 mm previo a la confluencia. También hay estenosis de la porción craneal de la vena cava superior, el diámetro del lumen a este nivel corresponde al diámetro del catéter de diálisis; su segmento intracardíaco, caudal al cayado de la vena ácigos, está permeable y de calibre normal. Vena cava inferior permeable y de calibre normal. Adenopatías mediastínicas e hiliares bilaterales, la mayor en la región paratraqueal inferior derecha, mide 21 mm. Osteopenia. No se observa lesiones óseas de aspecto destructivo. Fracturas antiguas bilaterales de arcos costales y en algunos cuerpos vertebrales dorsales y lumbares altos, sin cambios. Catéter venoso central derecho, con extremo distal insinuado en aurícula derecha.

Impresión:
Signos de trombosis crónica de venas yugulares internas, venas braquiocefálicas y segmento alto de la vena cava superior, según lo descrito. Moderado derrame pleural bilateral, de mayor cuantía. Aparición de pequeños focos de condensación bilaterales. Enfermedad pulmonar intersticial difusa fibrosante, con elementos que sugieren un diagnóstico alternativo a UIP; considerar una neumonitis por hipersensibilidad. Resto del estudio sin cambios significativos.